HALLAZGOS: Árbol tráqueo-bronquial principal permeable. Moderado derrame pleural izquierdo, asociado a atelectasia pasiva del parénquima adyacente. Leve derrame pleural derecho. No se observa linfonodos mediastínicos aumentados de tamaño. Tronco de arteria pulmonar de calibre aumentado, mide hasta 34mm. Resto de grandes vasos mediastínicos de trayecto y calibre normal. Corazón de tamaño normal.
IMPRESIÓN: Derrame pleural moderado izquierdo y leve a derecha. Dilatación de tronco de arteria pulmonar, hallazgo que pudiera estar en contexto de hipertensión pulmonar.